HALLAZGOS: Vía aérea principal permeable. No se observa focos de condensación ni nódulos pulmonares sospechosos. No se observa derrame pleural. Aumento de calibre de la aorta ascendente hasta 44 mm. Calcificaciones parietales escasas en la aorta ascendente proximal y en el arco. El tronco pulmonar mide 30 mm. Corazón de tamaño normal. Calcificaciones coronarias. No se observa derrame pericárdico. Linfonodos mediastínicos de tamaño normal. Esqueleto torácico sin lesiones destructivas. Imágenes hipodensas hepáticas de aspecto quístico, la mayor en el lóbulo izquierdo de 24 mm.
IMPRESIÓN: Dilatación de aorta ascendente. Ateromatosis aortocoronaria.